Informe de TC de tórax
Descripción de hallazgos: El árbol tráqueo bronquial principal se observa permeable. Tubo endotraqueal en posición adecuada. Compromiso enfisematoso pulmonar leve a moderado. Pequeña imagen de condensación periférica en la base del lóbulo inferior izquierdo posiblemente por fenómenos hipoventilatorios. Nódulo de 6 mm. de diámetro paracisural en el lóbulo superior derecho. Estructuras vasculares mediastínicas sin alteraciones salvo algunas placas calcificadas en las paredes aórticas. Tronco de la arteria pulmonar de calibre normal. Cámaras cardíacas de tamaño normal. Derrame pericárdico laminar.